Tomografía computada de tórax

Hallazgos:
Vía aérea central principal permeable. No identifico focos de condensación ni nódulos sospechosos mayores de 3 mm. Fina banda atelectásica basal posterior izquierda. Nódulo de 3 mm de morfología triangular en el segmento basal lateral del lóbulo inferior izquierdo, posiblemente un linfonodo intrapulmonar. Grandes vasos mediastínicos permeables, de calibre y trayecto conservados. La aorta ascendente presenta un diámetro máximo de 39 mm. Corazón de tamaño normal, con moderada calcificación valvular aórtica. Pericardio fino, sin derrame. Superficies pleurales sin alteraciones. No se identifican adenopatías mediastínicas, hiliares ni axilares. Calcificación axilar izquierda, posiblemente un linfonodo calcificado. Esqueleto torácico sin lesiones agresivas evidentes.

Impresión:
Estudio sin evidencia de adenopatías en el tórax. Calcificación del plano valvular aórtico, mayor a lo esperable para la edad.